Hallazgos: Examen técnicamente adecuado, con buena opacificación de la arteria pulmonar y sus ramas. No se observan defectos de llene en el árbol arterial pulmonar compatibles con trombos. Tronco de la arteria pulmonar de 21 mm de diámetro. Cámaras cardiacas de tamaño conservado, con relación VD/VI < 1. Aorta de trayecto y calibre conservado, con calcificaciones parietales. Calcificaciones parietales coronarias. No se observan linfonodos mediastínicos aumentados de tamaño. Superficies pleurales y pericardio sin alteraciones. Árbol traqueo-bronquial principal permeable. Engrosamiento bronquial basal bilateral e impactación mucosa de la vía aérea. No se observan imágenes de condensación. Áreas de enfisema centrolobulillar y paraseptal en lóbulos superiores de leve cuantía y de moderada cuantía en ambos lóbulos inferiores, donde además se observan bulas de predominio derecho de hasta 46 mm. Focos de vidrio esmerilado en ambas bases, más acentuado a izquierda por atelectasia parcial periférica. Nódulo subpleural en el segmento lateral del lóbulo medio, mide 7 mm. Hernia hiatal por deslizamiento. Esqueleto torácico sin lesiones. Pequeña hernia de Bochdaleck derecha. Quiste renal derecho.
Impresión: Examen sin evidencias de tromboembolismo pulmonar. Enfisema pulmonar bilateral, con bulas en ambas bases pulmonares. Signos inflamatorios bronquiales. Nódulo pulmonar derecho de naturaleza indeterminada. Ateromatosis aórtica y coronaria.